TC de tórax

Descripción de hallazgos:
Árbol traqueo bronquial principal permeable. Mínimo enfisema centrolobulillar. Atelectasias subsegmentarias singulares. No se observan focos de condensación ni nódulos pulmonares sospechosos. Superficies pleurales y pericardio sin alteraciones. Grandes vasos mediastínicos de trayecto y calibre conservado. Reservorio de quimioterapia en hemitórax izquierdo, en la región anterosuperior, con catéter con extremo distal en vena cava superior. Corazón de tamaño normal. Linfonodos mediastínicos de tamaño conservado. No se observan adenopatías axilares. Tiroides de tamaño normal, presenta nódulo hipodenso en el lóbulo tiroideo izquierdo. Cambios degenerativos de columna dorsal. No se observa lesiones óseas de aspecto agresivo. Mama izquierda con leve aumento de densidad, asociado a engrosamiento del plano cutáneo, posiblemente cambios post tratamiento. Pequeña hernia hiatal por deslizamiento.

Impresión:
Sin evidencias de compromiso intratorácico de su patología de base. Examen no presenta cambios significativos para consignar.